Informe de TC de tórax

Hallazgos:
Árbol traqueo-bronquial principal permeable. Patrón de atenuación en mosaico en ambos pulmones, más evidente en espiración, compatible con atrapamiento aéreo. Discreto aumento de grosor de las paredes bronquiales. No se observa imágenes de condensación ni nódulos pulmonares sospechosos. Adherencias pleuroparenquimatosas apicales derechas, de aspecto secuelar. Bandas atelectásicas en lóbulo medio y ambos lóbulos inferiores. No se observa derrame pleural. Corazón con discreto crecimiento de cámaras derechas. Pericardio sin alteraciones. Grandes vasos mediastínicos de calibre conservado. El tronco de la arteria pulmonar mide de 22 mm. No se observan adenopatías mediastínicas, hiliares ni axilares. Esqueleto torácico sin lesiones óseas de aspecto agresivo. Espondilosis dorsal.

Impresión:
Signos sugerentes de patologia obstructiva de vía aérea pequeña. Adherencias pleuroparenquimatosas apicales derechas y atelectasias subsegmentarias en lóbulo medio y lóbulos inferiores, de aspecto cicatricial. Dilatación de cámaras cardiacas derechas.